Informe de TC de tórax
Descripción de hallazgos: Árbol traqueo-bronquial principal permeable. Pulmones adecuadamente insuflados, sin imágenes de condensación ni nódulos sospechosos. Superficies pleurales sin alteraciones. Leve derrame pericárdico. Corazón aumentado de tamaño. Grandes vasos mediastínicos de trayecto y calibre normales. No se observan linfonodos mediastínicos aumentados de tamaño. Esqueleto torácico sin lesiones traumáticas ni infiltrativas evidentes. Pequeño nódulo tiroideo de 3 mm a derecha. Se sugiere complementar con ultrasonido de forma diferida.
Impresión: Cardiomegalia. Leve derrame pericárdico.